TC de tórax

Hallazgos:
Artefacto de movimiento. Aorta torácica permeable y de calibre conservado, sin imágenes parietales espontáneamente hiperdensas ni flap de disección. Troncos supraaórticos, permeables, de calibre normal y alongados, con algunas placas de ateromas parietales calcificadas. Adyacente a la porción proximal de la arteria subclavia derecha se identifica una imagen ovalada, espontáneamente hiperdensa que mide aproximadamente 31 x 19 mm, en estrecho contacto con la rama intercostal superior derecha. No se observa extravasación del medio de contraste en esa región. Origen del tronco celíaco, arteria mesentérica superior y arterias renales permeables y de calibre conservado. Tronco de la arteria pulmonar aumentado de calibre hasta 33 mm. Pequeño defecto de llene lineal en vena yugular interna izquierda sugerente de trombo. Corazón de tamaño conservado. Linfonodos mediastínicos e hiliares menores de 10 mm. Tráquea y bronquios fuentes permeables. Atelectasia del segmento posterior del lóbulo superior derecho, lóbulo medio, lóbulo inferior derecho y parte del lóbulo inferior izquierdo. Leve derrame pleural bilateral. No se observa neumotórax. Aumento de densidad del tejido adiposo subcutáneo de la pared torácica, especialmente en la región antero lateral derecha. Estructuras vasculares dilatadas y tortuosas en la región subcutánea de la pared torácica anterior izquierda.

Impresión:
Pequeño hematoma adyacente a la arteria subclavia derecha sin signos de sangrado activo. Atelectasia parcial del lóbulo superior derecho, lóbulo medio y lóbulo inferior izquierdo y de gran parte del lóbulo inferior derecho. Leve derrame pleural bilateral. Aumento de calibre del tronco de la arteria pulmonar. Edema del tejido adiposo subcutáneo en la pared torácica.